Hallazgos:
Arbol traqueo bronquial principal permeable. En el parénquima pulmonar se demuestra compromiso difuso caracterizado por opacidad reticulares finas intralobulillares, bronquioloectasias por tracción e interfases irregulares, de predominio cortical y en lóbulos inferiores. Disminución de volumen de lóbulos superiores asociado a atelectasia cicatricial biapicales. En cortes que incluyen abdomen se advierte pequeñas imágenes nodulares, corticales en riñón izquierdo hiperdensas que pueden corresponder a quistes hemorrágicos y nefrolitiasis izquierda. Adenopatías paratraqueales inferiores y prevasculares. Dilatación difusa del esófago torácico.

Impresión:
Enfermedad pulmonar intersticial con elementos de fibrosis, de patrón no UIP. Nefrolitaisis. Pequeños quiste hemorrágicos renales, eventualmente caracterizar con ultrasonido. Adenopatías mediastínicas. Dilatación esofágica en el contexto de su enfermedad de base.